HALLAZGOS: Masa pulmonar central derecha con algunas calcificaciones puntiformes en su interior, que amputa el bronquio del lóbulo medio provocando atelectasia global del mismo y de parte del segmento superior del LID. Esta lesión se acompaña de engrosamiento de la pared posterior del bronquio fuente derecho hasta la carina. Múltiples nódulos sólidos con distribución aleatoria en forma bilateral. Engrosamiento del intersticio axial y periférico pulmonar derecho, especialmente en el lóbulo superior. Conglomerados de adenopatías supraclaviculares, axilares, prevasculares, retrotraqueales, paratraqueales superiores e inferiores derechas, hiliares derechas, subcarinales, paraesofágicas y paraaórticas, de hasta 16 mm de diámetro. Corazón de tamaño normal. Pericardio sin alteraciones. Grandes vasos mediastínicos de trayecto y calibre normales. Ateromatosis calcificadas de arteria aorta y sus ramas coronarias. No se observa derrame pleural. Lesiones osteolíticas expansivas que comprometen la 5º y 8ª costillas derechas y la 9na izquierda y parte del cuerpo de la escápula izquierda.
IMPRESIÓN DIAGNÓSTICA: Masa pulmonar central derecha de aspecto neoplásico asociada a compromiso secundario caracterizado por múltiples nódulos pulmonares bilaterales, adenopatías mediastínicas, axilares y supraclaviculares bilatearales y lesiones osteolíticas. Ateromatosis aortocoronaria.